TC DE TÓRAX
DESCRIPCIÓN DE HALLAZGOS: Árbol traqueo bronquial principal permeable. No se observa condensación. Atelectasias subsegmentarias en lóbulos inferiores. Mínimo enfisema centrolobulillar de lóbulos superiores, sin cambios. Los nódulos de hasta 5 mm del segmento apicoposterior del lóbulo superior izquierdo (Imagen 147), segmento lateral de lóbulo medio (Imagen 181) y segmento basal anterior del lóbulo inferior derecho (Imagen 213), sin cambios significativos de tamaño. No han aparecido nuevos nódulos. Superficies pleurales y pericárdicas sin alteraciones. Corazón de tamaño conservado. Vena cava izquierda persistente que llega al seno coronario, descrita en estudio previo. Arteria pulmonar de calibre aumentado, mide 34 mm. Origen de la arteria carótida común izquierda desde el tronco arterial braquiocefálico derecho. No se observa linfonodos mediastínicos aumentados de tamaño. Tiroides pequeña, con nódulos parcialmente calcificados, sin cambios. Quistes hepáticos y parapiélicos renales izquierdos.
IMPRESIÓN: Nódulos pulmonares bilaterales de naturaleza indeterminada, estables respecto a estudio previo. Dilatación de la arteria pulmonar. Vena cava superior izquierda persistente.